TC DE TÓRAX

HALLAZGOS:
En este estudio no angiográfico se observa un defecto de llene en ramas de la arteria pulmonar basal del LID y apical del LSD. Árbol traqueo-bronquial principal permeable. Contenido mucoso en la tráquea y bronquio fuente derecho. Atelectasias bibasales. Patrón en vidrio esmerilado de ambos lóbulos superiores y lóbulo medio, de significativa mayor magnitud a derecha, este último asociado a engrosamiento intersticial interlobulillar, con aspecto de “crazy paving” y discretas áreas de relleno alveolar. Engrosamiento intersticial intra e interlobulillar bibasal periférico y en el aspecto inferior del LM y língula, asociado a bronquiectasias por tracción y líneas septales. No observo imágenes nodulares sospechosas. Derrame pleural bilateral moderado, no loculado, de mayor cuantía a derecha. Derrame pericárdico laminar. Corazón de tamaño aumentado a expensas de la aurícula izquierda y rectificación del tabique interventricular. Relación VD/ VI mayor de 1. Adelgazamiento de la región apical del VI, con una tenue imagen lineal hipodensa subendocárdica. Calcificaciones coronarias. Leve dilatación de la aorta ascendente, mide 40 mm de diámetro, con trayecto tortuoso del aorta descendente. Tronco de la arteria pulmonar mide 28 mm. Resto de los grandes vasos mediastínicos de trayecto y calibre normales. No se observan linfonodos mediastínicos aumentados de tamaño. Esqueleto torácico sin lesiones destructivas.

IMPRESIÓN DIAGNÓSTICA:
Tromboembolismo pulmonar de aspecto agudo derecho. Patrón en vidrio esmerilado bilateral asimétrico, mayor a derecha asociado a engrosamiento septal interlobulillar que pueden estar en contexto inflamatorio - infeccioso. Parece menos probable un edema pulmonar asimétrico. Derrame pleural bilateral moderado, mayor a derecha y derrame pericárdico laminar. Signos de enfermedad pulmonar intersticial con elementos de fibrosis. Cardiomegalia secuelas isquémicas en VI. Ateromatosis coronaria. Dilatación de la aorta ascendente.